TC de tórax
Hallazgos: Vía aérea principal permeable. Pequeños divertículos traqueales de 4 mm de diámetro mayor. Pulmones adecuadamente insuflados, sin identificarse focos de condensación. Pequeño nódulo pulmonar de 2 mm en el segmento lingular inferior. No se identifica derrame pleural ni neumotórax. Grandes vasos mediastínicos de configuración habitual. No se identifican linfonodos aumentados de tamaño. Aorta torácica de calibre normal.
Impresión: Nódulo pulmonar izquierdo de naturaleza indeterminada.